TOMOGRAFÍA COMPUTADA DE TÓRAX

DESCRIPCIÓN DE HALLAZGOS:
Nódulo pulmonar paracisural de 16 mm en el núcleo del lóbulo inferior derecho, entre la arteria para el segmento basal medial y basal anterior y en estrecho contacto con la pared anterior del bronquio basal común. Tiene una densidad basal de 43 UH , con un peak de enriquecimiento a los 3 minutos alcanzando 98 UH (enriquecimiento neto de 53 UH).